Hallazgos: Árbol tráqueo bronquial principal permeable. Grandes vasos mediastínicos de trayecto normal. Leve dilatación de la aorta ascendente mide 4 cm en su eje mayor. Aorta descendente y tronco de la arteria pulmonar de calibre normal. Pulmones bien insuflados sin imágenes de condensación ni nódulos. Atelectasia subsegmentaria basal derecha y en el segmento anterior del lóbulo superior izquierdo. Nódulo subpleural basal derecho de 11 mm. Engrosamiento pleural izquierdo de 16 mm. Pequeño foco con densidad de partes blandas adyacente a la arteria subclavia izquierda, de menor tamaño. Conglomerado de adenopatías supraclaviculares izquierdas parcialmente visualizadas. Adenopatías paracardiaca izquierda, la mayor de 16 mm. La adenopatía retrocrural mide actualmente 8 mm. No se observa derrame pleural ni neumotórax. Corazón de tamaño normal. Se observa derrame pericárdico. Suturas de esternotomía continuas. Lesión de aspecto quístico a nivel de la mama derecha de 28 mm. Reservorio de quimioterapia en región pectoral derecha. Cambios postquirúrgicos de tiroidectomía derecha. Nódulo tiroideo izquierdo de 9 mm. Ascenso del hemidiafragma izquierdo.
Impresión diagnóstica: Engrosamiento pleural basal izquierdo y adyacente a la arteria subclavia izquierda de menor tamaño. Adenopatías paracardiacas izquierdas estables. Leve disminución de tamaño de adenopatía retrocrural. Nódulo subpleural basal derecho. Lesión de aspecto quístico a nivel de la mama derecha. Se sugiere correlacionar con antecedentes. Leve dilatación de la aorta ascendente. Nódulo tiroideo izquierdo.